TC DE TÓRAX
DESCRIPCIÓN DE HALLAZGOS: Árbol traqueo bronquial principal permeable. Multiples focos de relleno alveolar asociados a disminución de volumen, de distribución preferente peribroncovascular si bien también hay algunos focos periféricos, respecto a examen previo estos focos han aumentado en número, especialmente apareciendo múltiples focos de pequeño tamaño en los lóbulos superiores, no se observa áreas de panalización ni lesiones cavitadas. No se ve aenopatias. Corazon y grandes vasos sin alteraciones, no se ve derrame pleural ni pericardico.
IMPRESIÓN DIAGNÓSTICA: Compromiso pulmonar difuso, caracterizado por áreas múltiples de relleno alveolar, que han aumentado con respecto a estudio previo disponible. Los diagnósticos diferenciales incluyen la neumonia organizada y neoplasia bronquiolo-alveolar, considerar estudio histológico.